TC de tórax
Hallazgos: Árbol traqueo-bronquial principal permeable. Atelectasia pasiva del lóbulo inferior derecho. Engrosamiento septal liso bilateral, de distribución predominantemente central, asociado a engrosamiento del intersticio peribroncovascular. Banda atelectásica en el lóbulo superior derecho. No se identifican nódulos pulmonares. Superficies pleurales y pericardio sin alteraciones. Derrame pleural moderado a derecha y leve a izquierda, sin signos de loculación. Corazón aumentado de tamaño. Grandes vasos mediastínicos de trayecto y calibre normales. Moderada calcificación aortica, mínima calcificación coronaria. Adenopatías prevasculares de hasta 13 mm de diámetro. Esqueleto torácico sin lesiones agresivas.
Impresión: Cardiomegalia asociada a engrosamiento septal pulmonar liso y derrame pleural bilateral, hallazgos compatibles con insuficiencia cardiaca congestiva. Atelectasia pasiva de lóbulo inferior derecho. Ateromatosis aórtica, coronaria y de troncos supra-aórticos.